Tomografía computada de tórax

Hallazgos:
Árbol traqueo-bronquial principal permeable. Pulmones adecuadamente insuflados, sin imágenes de condensación ni nódulos. Grandes vasos mediastínicos sin alteraciones. Artera pulmonar mide 23 mm, aorta ascendente 29 mm y descendente 19 mm. No se observan linfonodos aumentados de tamano. Corazón de tamaño normal. Pericardio sin alteraciones. No se observa derrame pleural. Esqueleto torácico sin lesiones.

Impresión diagnóstica:
Examen sin hallazgos patológicos.